Informe de TC de tórax

Hallazgos:
Árbol traqueo-bronquial principal permeable. Se ha retirado cánula de traqueostomía. Las opacidades pulmonares bilaterales han disminuido de densidad, opacidad residual en vidrio esmerilado asociado a retículo, sin consolidación, leve retracción en LSI. Ha desaparecido el derrame pelural. No se observa neumotórax. Corazón de tamaño normal. Aorta con calcificaciones parietales. Dilatación de la aorta ascendente de 45 mm. Tronco de la arteria pulmonar de 27 mm. No se observan linfonodos mediastínicos aumentados de tamaño. Esqueleto torácico sin lesiones. Via venosa de inserción periférica izquierda con extremo distal en vena cava superior.

Impresión:
Disminución de las opacidades pulmonares. Resolución del derrame plaural.